DESCRIPCIÓN DE HALLAZGOS:
Tubo traqueal bien situado. En el parénquima pulmonar persisten las extensas opacidades en vidrio esmerilado y focos de condensación bibasal de similares características que en estudio anterior. Ha disminuido sin embargo la condensación en el segmento superior del lóbulo inferior derecho. Se ha agregado leve derrame pleural bilateral. Grandes vasos mediastínicos y corazón sin cambios. Vía venosa con extremo insinuado en la aurícula derecha. Sonda enteral avanzada al abdomen. No se observan linfonodos hiliares o mediastínicos aumentados de tamaño.

IMPRESIÓN DIAGNÓSTICA:
Persistencia de las extensas opacidades pulmonares con leve disminución del compromiso alveolar en el pulmón derecho. Leve derrame pleural bilateral.